HALLAZGOS: Las adenopatías cervicales inferiores y mediastínicas han aumentado de tamaño, de modo que el conglomerado yugular inferior derecho actualmente mide 37 mm., el conglomerado para traqueal mide 22 mm., y en la región subcarinal alcanza un espesor aproximado de 17 mm. También ha aumentado de tamaño un área de consolidación masiforme del lóbulo superior derecho, y que mide 33 mm., el nódulo del lóbulo superior izquierdo también ha aumentado de tamaño, pues mide 13 mm. Se han hecho más evidentes múltiples nódulos pulmonares bilaterales de 4-5 mm. Engrosamiento de los septos interlobulillares finamente nodular en el campo pulmonar derecho. La masa pulmonar descrita produce estenosis crítica de la vena pulmonar superior derecha. Moderado derrame pericárdico. Vena cava superior permeable. No hay derrame pleural.
IMPRESIÓN: Control de neoplasia diseminada que muestra progresión de la enfermedad caracterizado por aumento de tamaño de los conglomerados de adenopatías cervical, inferior y mediastínica, aumento del número y tamaño de los nódulos pulmonares, y de la masa del lóbulo superior derecho. Derrame pericárdico no evidente en estudio previo.